TC DE TÓRAX
HALLAZGOS: Tubo traqueal con extremo a 58 mm de la carina. Vía aérea principal permeable, con algunas secreciones en el lumen de la tráquea. Pulmones severamente hipoinsuflados. Atelectasia completa del lóbulo inferior izquierdo y de gran parte del lóbulo inferior derecho, así como, en menor medida, del segmento ápico-posterior del lóbulo superior izquierdo y de la língula. No se observa nódulos sospechosos. Leve derrame pleural bilateral, con densidad de agua. Grandes vasos mediastínicos permeables. Catéter de arteria pulmonar por vía yugular derecha, con extremo en arteria para el lóbulo inferior izquierdo. Catéter central izquierdo con extremo insinuado en vena cava superior. Corazón de tamaño conservado. Linfonodos mediastínicos de tamaño normal. Sonda enteral con extremo en estómago. Catéter de derivación con trayecto subcutáneo torácico anterior derecho.
IMPRESIÓN: Atelectasia lobar inferior izquierda y parcial del lóbulos inferior derecho y superior izquierdo. Derrame pleural bilateral.